HALLAZGOS:
Vía aérea principal traqueo-bronqueal permeable. Focos de condensación en segmento basal posterior del lóbulo inferior derecho, peribroncovasculares, los mayores no presentes en examen previo. Ha desaparecido el foco de relleno alveolar previamente visible en el segmento superior del mismo lóbulo y persisten pequeños focos periféricos del segmento basal posterior. No se observa nódulos pulmonares mayores de 4 mm. Banda parenquimatosa en lóbulo inferior izquierdo, de aspecto cicatricial. Superficies pleurales y pericárdicas sin alteraciones. Corazón de tamaño normal. Grandes vasos mediastínicos de trayecto y calibre normal. El tronco de la arteria pulmonar mide 23 y la aorta ascendente mide 26 mm. No se observan linfonodos mediastínicos de más de 10 mm. Linfonodo hiliar derecho de 10 mm. Esqueleto torácico sin alteraciones destructivas. Leve aumento difuso de tamaño de la glándula tiroides.

IMPRESIÓN:
Foco de relleno alveolar en LID. Por su naturaleza migratoria considerar neumonía organizada. Adenopatía hiliar derecha, inespecífica. Bocio difuso.